TOMOGRAFÍA COMPUTADA DE TÓRAX
HALLAZGOS: Árbol tráqueo-bronquial principal permeable, ya no se ve contenido endobronquial derecho. Canula de traqueostomia a 4 cm de la carina. Grandes vasos mediastínicos de trayecto y calibre normal. Catéter venoso en aurícula derecha. Pulmones bien insuflados. Presentan sendas condensaciones basales y del segmento apicoposterior del lóbulo superior izquierdo. Respecto a estudio previo la condensación de lóbulos inferiores ha aumentado, pero los lóbulos superiores se ven menos comprometidos. Derrame pleural leve con componente cisural a izquierda, sin variacion. El derrame derecho ha disminuido significativamente. No se observa linfonodos mediastínicos aumentados de tamaño. Corazón de tamaño aumentado
IMPRESIÓN DIAGNÓSTICA: Condensaciones bibasales sugerentes de neumonía. Cardiomegalia. Derrame pleural, menor que en estudio previo.